INFORME DE TC DE TÓRAX

HALLAZGOS:
Vía aérea principal permeable, con escasas secreciones traqueales. No se observan focos de condensación. Nódulos pulmonares sólidos bilaterales de distribución aleatoria y discreto predominio en los lóbulos inferiores, identificándose discreto mayor tamaño de algunos de estos. En particular, su ubicación segmentaria y tamaño son los siguientes: - Lateral del lóbulo medio, 5 mm (antes 3 mm, imagen 208). - Lingular inferior, 3 mm (antes 2 mm, imagen 221). - En la bifurcación de los bronquios segmentarios basales posterior y lateral del lóbulo inferior izquierdo, 11 mm (antes 9 mm, imagen 236) - Basal lateral del lóbulo inferior derecho, 12 mm (antes 10 mm, imagen 246). - Basal lateral del lóbulo inferior izquierdo, 7 mm (antes 4 mm, imagen 251). Estabilidad en tamaño de los restantes nódulos, los mayores se ubican en los segmentos basal posterior del lóbulo inferior derecho (8 mm, imagen 213) y basales anteromedial y lateral del lóbulo inferior izquierdo (6 mm; imágenes 256 y 263). No se identifican nuevos nódulos. Discreta progresión de las opacidades en vidrio esmerilado, retículo y bronquiolectasias por tracción bilaterales. Presentan distribución predominantemente periférica, con mayor compromiso basal, pero se observa algunas zonas de vidrio esmerilado peribroncovascular en lóbulos inferiores. No se observa panal. No se observa derrame pleural ni pericárdico. Corazón de tamaño normal. Ateromatosis coronaria. Mínima dilatación de la aorta ascendente de 40mm, sin cambios. Restantes grandes vasos mediastínicos de calibre normal. El tronco de la arteria pulmonar mide 24 mm. Ateromatosis aórtica y de vasos supraaórticos. No se observan linfonodos mayores de 10 mm. No se identifican lesiones óseas de aspecto agresivo. Cambios degenerativos de la columna dorsolumbar. Hígado de contorno algo nodular, con tamaño y densidad normales. Clips post nefrectomía total izquierda y en el lecho vesicular.

IMPRESIÓN DIAGNÓSTICA:
Mayor tamaño de algunos nódulos pulmonares bilaterales. Enfermedad pulmonar intersticial difusa con elementos de fibrosis y leve progresión. El predominio de vidrio esmerilado sugiere un diagnóstico alternativo a neumonía intersticial usual, considerar neumonía intersticial no específica (NSIP) fibrótica. Resto del estudio sin cambios.